Informe de TC de tórax

Descripción de hallazgos:
Arbol tráqueo bronquial principal permeable. Opacidades reticulares periféricas bilaterales con un gradiente ápico basal, asociada a bronquiectasias y bronquiolectasias por tracción, sin fenómenos de panalización. Banda atelectásica de aspecto cicatricial asociado a bronquiectasia del bronquio subsegmentario lingular superior. En el segmento superior del LID se observa un nódulo pulmonar subsólido de 17 mm. No se observan focos de condensación. Corazón de tamaño normal. No se observa derrame pericárdico. Grandes vasos mediastínicos de calibre normal. Arteria subclavia aberrante derecha que discurre por el aspecto posterior del esófago. Placas calcificadas de aorta torácica y sus ramas supraaórticas y coronarias. Linfonodos aorto-pulmonares, paravertebrales inferiores derechos, subcarinales y subaaróticos aumentados de tamaño, el mayor de ellos mide 14 mm. No se observa derrame pleural. Esqueleto torácico sin lesiones óseas destructivas. Lesión hepática derecha hipodensa de 33 mm.

Impresión:
Enfermedad pulmonar difusa fibrosa, con patrón posible de UIP. Atelectasia y bronquiectasia cicatriciales subsegmentaria lingular superior. Nódulo subsólido en el LID, de aspecto indeterminado. Arteria subclavia derecha aberrante. Linfoadenopatía mediastínicas de aspecto inespecífica. Lesion hipodensa hepática derecha que se sugiere estudiar dirigidamente.